Informe de TC de tórax
Descripción de hallazgos: Examen limitado por artefacto de movimiento Árbol tráqueo-bronquial principal permeable. Pulmones hipoinsuflados. Nódulo de 7 mm y otro de 5 mm en el segmento anterior del LSD. Nódulo parcialmente cálcico en el segmento posterior del LSD de 10 mm. No se observa derrame pleural. Se observan linfonodos paratraqueales superiores e inferiores derechos, subcarinales y paraesofagicos y paraaorticos, menores de 10mm. Grandes vasos mediastínicos de trayecto y calibre normal. Se identifican calcificaciones parietales aorticas y coronarias Corazón de tamaño normal. Línea venosa subclavia derecha, con su extremo en aurícula derecha. Aumento de la atenuación del tejido adiposo perirrenal bilateral.
Impresión: Nódulos pulmonares sólidos en el LSD de naturaleza indeterminada. Ateroesclerosis aortica y coronaria